Tomografía computada de tórax
Hallazgos: Tubo traqueal a 49 mm de la carina. Vía aérea principal permeable, con algunas secreciones traqueales. Persistencia de las condensaciones bilaterales de predominio periférico y en lóbulos superiores, de similar extensión, con algunas de leve menor densidad. Ha aumentado el derrame pleural en forma bilateral, siendo moderado a severo a derecha, con componente intracisural y moderado a izquierda. Atelectasia completa de lóbulos inferiores y parcial de lóbulos superiores y língula. Corazón sin cambios. Pericardio con mínima cantidad de líquido. Similar dilatación del tronco de la arteria pulmonar. Adenopatías mediastínicas, sin cambios significativos. Dos catéteres venosos centrales derechos, uno con extremo distal en vena cava superior y el otro en aurícula derecha. Sonda enteral con extremo distal infradiafragmático.
Impresión: Condensaciones bilaterales persistentes de predominio periférico en lóbulos superiores, pudieran traducir signos de organización. Aumento del derrame pleural bilateral, actualmente de moderada cuantía, con atelectasia completa de lóbulos inferiores. Resto del estudio sin cambios.